Antecedentes clínicos:
Nódulo pulmonar en lóbulo inferior derecho de 4 mm. Se compara con tomografía de enero de 2017.

Descripción de hallazgos:
Vía aérea principal permeable. No se observa focos de condensación. Persiste pequeño nódulo de 4 mm en el segmento superior del lóbulo inferior derecho (imagen 153), sin variaciones significativas. No han aparecido otros nódulos. Superficie pleural lisa, sin derrame. Grandes vasos mediastínicos de calibre normal, con calcificaciones parietales en la aorta. Corazón de tamaño normal, sin derrame pericárdico. Linfonodos mediastínicos de tamaño normal. Pequeña hernia hiatal por deslizamiento. Aumento de tamaño de la glándula tiroides, especialmente del lóbulo derecho. Esqueleto torácico sin lesiones destructivas. Imágenes hipodensas hepáticas en el segmento VI de hasta 20 mm, de aspecto quístico.

Impresión diagnóstica:
Pequeño nódulo pulmonar del lóbulo inferior derecho, estable. Pequeña hernia hiatal. Bocio. Ateromatosis aórtica.